Tomografía computada de tórax
Hallazgos: Árbol traqueo-bronquial principal permeable. No se observa imágenes de condensación ni nódulos sospechosos. No se observa derrame pleural. Pericardio sin alteraciones. Corazón de tamaño normal. Grandes vasos mediastínicos de trayecto y calibre normales. No se observan linfonodos mediastínicos aumentados de tamaño. Acuñamiento anterior del cuerpo vertebral T6, por fractura flexo compresiva no reciente, conocida. No se observan otras lesiones óseas destructivas.
Impresión diagnóstica: Fractura de cuerpo vertebral T6 con acuñamiento anterior, no reciente.